Antecedentes clínicos: Covid 19 confirmado con síntomas hace 14 días. Dos días con disnea.
Hallazgos: Vía aérea central principal permeable. Focos de condensación y algunas opacidades en vidrio esmerilado periféricos en el aspecto basal y posterior de ambos lóbulos inferiores, que comprometen parcialmente a derecha los segmentos superior y basales lateral y posterior del LID. En LII se observa compromiso parcial de los segmentos basales anteromedial, lateral y posterior, con algunas bandas parenquimatosas basales característicamente de distribución subpleural. Grandes vasos mediastínicos de calibre normal. Pericardio fino, sin derrame. No se observa derrame pleural. Linfonodos del mediastino menores de 10mm. Esqueleto torácico sin lesiones agresivas.
Impresión diagnóstica: Focos de condensación y opacidades en vidrio esmerilado en lóbulos inferiores, con patrón compatible con compromiso infeccioso por etiología de referencia.